TC de tórax

Hallazgos:
Árbol tráqueo-bronquial principal permeable. Grandes vasos mediastínicos de trayecto y calibre normal. Nódulo de 3 mm. en el lóbulo superior derecho. Densidad lineal apical derecha, de aspecto cicatricial. Pequeñas opacidades nodulares centrolobulillares en la periferia del lóbulo medio, sugerentes de bronquiolitis. Opacidades en vidrio esmerilado periféricas en el LII y escasas en e LID. No se observa derrame pleural. Adenopatías axilares bilaterales, para traqueales, subcarinales e hiliares bilaterales de hasta 15 mm. de diámetro menor. Adenopatía en la cadena mamaria izquierda. Corazón de tamaño normal.

Impresión diagnóstica:
Adenopatias axilares, mediastinicas e hiliares. Opacidades centrolobulillares y en vidrio esmerilado que puede corresponder a un compromiso inflamatorio distal. Nódulo pulmonar derecho, de naturaleza indeterminada.